Hallazgos: Tráquea y bronquios principales permeables. Pulmones bien insuflados, no se observan imágenes de condensación. Opacidad alargada de 11 x 4 mm adosada a la cisura menor (imagen 109). Nódulos inferiores a 4 mm poligonales adosados a la cisura izquierda (imagen 101, 83). Los nódulos descritos presentan características de linfonodos típicos y no han variado. Opacidad mal delimitada en vidrio esmerilado relación a osteofitos en la región medial del lóbulo inferior derecho, con aspecto de fibrosis posicional y que no ha variado significativamente. No han aparecido nuevos nódulos. Quiste aéreo de 6 mm en lóbulo superior derecho. Superficies pleurales sin alteraciones. Corazón de tamaño normal. Pericardio sin alteraciones. Grandes vasos de calibre y trayecto conservados. Ateromatosis aórtica calcificada. No se observan linfonodos mediastínicos mayores de 10 mm, algunos presentan pequeñas calcificaciones. No se observan lesiones óseas traumáticas ni destructivas. Cambios degenerativos en columna dorsal.
Impresión: Nódulos pulmonares de aspecto benigno, estables.